TC de tórax
Hallazgos: Árbol tráqueo-bronquial principal permeable. Grandes vasos mediastínicos de trayecto y calibre normal. Pulmones bien insuflados. No se observa signos sugerentes de enfermedad intersticial. Pequeños nódulos sólidos menores de 5 mm de diámetro en ambos pulmones, de aspecto inespecífico. Pequeño quiste de 9 mm de diámetro en el seno costofrénico posterior del pulmón izquierdo. No se observa derrame pleural. No se observa linfonodos mediastínicos aumentados de tamaño. Corazón de tamaño normal. Dilatación esofágica.
Impresión: Sin evidencia de enfermedad intersticial pulmonar. Dilatación esofágica. Pequeños nódulos pulmonares de aspecto inespecífico.